Informe de TC de tórax
Hallazgos: Examen técnicamente adecuado, con buena opacificación de arteria pulmonar y sus ramas. No se observa defectos de llene de la arteria pulmonar y sus ramas compatibles con trombos. El tronco de la arteria pulmonar mide 28 mm de diámetro. Cámaras cardíacas de tamaño conservado, con relación VD/ VI menor a 1. Placas de ateroma parcialmente calcificadas en aorta torácica y troncos supraaórticos. Calcificación de arterias coronarias. Superficies pleurales y pericardio sin alteraciones. Linfonodos mediastínicos menores de 10 mm, sin cambios. Enfermedad pulmonar intersticial fibrosa avanzada caracterizada por distorsión de arquitectura pulmonar, bronquiectasias y bronquiolectasias de tracción, y extensa panalización con gradiente apicobasal, mayor hacia las bases, al comparar con estudio previo Dicha alteración tiene similar a extensión, si bien se advierte engrosamiento de la pared de las quistes, que puede reflejar un proceso inflamatorio - Infeccioso, o bien edema intersticial.. Focos nodulares basales derechos en el interior de las imágenes quísticas, sin cambios. Cambios degenerativos de la columna dorsal y acuñamiento anterior del cuerpo vertebral de T11.
Impresión diagnóstica: Examen sin evidencias de tromboembolismo pulmonar. Fibrosis pulmonar patrón UIP, de similar extensión al comparar con estudio previo. engrosamiento de la pared de las quistes en las bases pulmonares, que puede reflejar proceso inflamatorio - Infeccioso o edema intersticial